Descripción de hallazgos:
Tráquea y bronquios principales permeables. Focos de condensación y opacidades en vidrio esmerilado que comprometen los segmentos superiores de ambos lóbulos inferiores y basales posterior, lateral y anterior del lóbulo inferior izquierdo. Opacidad en vidrio esmerilado en el segmento medial del lóbulo medio (imagen 233). Nódulos pulmonares paracisurales bilaterales de morfología poligonal de hasta 7 mm (imagen 134, 145, 183, 202) con aspecto linfonodos intrapulmonares. Sin derrame pleural. Grandes vasos mediastínicos de trayecto y calibre habituales. Corazón de tamaño normal, sin derrame pericárdico. No se observa linfonodos mediastínicos ni hiliares mayores de 10 mm. Estructura ósea sin lesiones de aspecto agresivo.

Impresión:
Neumonia multifocal, en patrón típico de COVID 19.